TC DE TÓRAX
HALLAZGOS: Árbol traqueo-bronquial principal permeable. Leve engrosamiento bronquial y algunas bronquiectasias cilíndricas en lóbulo superior derecho, LM, lóbulos inferiores y língula. Impactaciones mucosas de la vía aérea distal. Pulmones sin imágenes de condensación. Banda atelectásica lingular. Pequeños nódulos pulmonares de hasta 3mm, inespecíficos. Además se observa algunos nódulos calcificados, benignos. No se observa nódulos sospechosos. Superficies pleurales y pericardio sin alteraciones. Corazón de tamaño normal. Grandes vasos mediastínicos de trayecto y calibre normales. Ateromatosis calcificada de la aorta y de arterias coronarias. No se observa linfonodos mediastínicos aumentados de tamaño. Esqueleto torácico sin lesiones traumáticas ni infiltrativas evidentes.
IMPRESIÓN DIAGNÓSTICA: Bronquiectasias bilaterales. Ateromatosis aórtica y de vasos coronarios.